Hallazgos:
Árbol traqueo bronquial principal permeable. Pulmones adecuadamente insuflados. Persisten nódulos subpleurales de 2 mm en el lóbulo medio descritos en el examen anterior, sin cambios significativos (img 78 y 71), . No se identifican otros nódulos pulmonares mayores a 4 mm, ni focos de condensación. Superficies pleurales sin alteraciones. Corazón de tamaño normal. Pericardio sin alteraciones. Grandes vasos mediastínicos de trayecto y calibre conservados. No se identifican linfonodos mediastínicos aumentados de tamaño. Esqueleto torácico sin lesiones destructivas, esternon de morfología en quilla, variante anatomica.

Impresión diagnóstica:
Pequeños nódulos pulmonares de aspecto benigno, estables.